Hallazgos: Árbol tráqueo-bronquial principal permeable. Dilatación quistica de algunas estructuras bronquiales en el segmento superior del lóbulo inferior izquierdo. Grandes vasos mediastínicos de trayecto y calibre normal. Pulmones bien insuflados, sin sombras de condensación ni nódulos. No se observa derrame pleural. Linfonodos mediastínicos aortopulmonres calcificados. Corazón de tamaño normal.
Impresión: Sin signos de diseminación intratorácica.